TC de tórax
Hallazgos: Examen técnicamente adecuado, con buena opacificación de la arteria pulmonar y sus ramas. Pequeño defecto de llene en de rama subsegmentaria basal lateral del LII, compatible con trombos. Tronco de la arteria pulmonar de 20 mm. Cámaras cardiacas de tamaño conservado, con relación VD/VI menor a 1. Aorta de calibre y trayecto normales. Ateromatosis cálcica aórtica y de vasos supra aórticos. Linfonodos mediastínicos de tamaño normal. Superficie pleural y pericardio sin alteraciones. Árbol traqueobronquial principal permeable. Focos de relleno alveolar multifocales, de predominio en lóbulos inferiores y LM, de distribución en parche y predominio periférico. Opacidades de atenuación en vidrio esmerilado en lóbulos superiores. No se observan lesiones traumáticas ni destructivas en el esqueleto toráxico. Incidentalmente se observa una imagen quística de 29 mm en el lóbulo hepático derecho.
Impresión: Tromboembolismo pulmonar subsegmentario izquierdo sin signos de sobrecarga ventricular derecha. Focos de relleno alveolar y vidrio esmerilado multifocales, inespecíficos. Ateromatosis cálcica aórtica y de vasos supraaórticos.